Hallazgos:
Aorta torácica de calibre y trayecto conservados en todos sus segmentos. Aorta ascendente mide 32 mm y descendente 24 mm. Placas ateromatosas calcificadas en arco aórtico. Tronco de la arteria pulmonar de 28 mm de diámetro. Cámaras cardiacas de tamaño conservado, con relación VD/VI < 1. No se observan linfonodos mediastínicos aumentados de tamaño. Superficies pleurales y pericardio sin alteraciones. Árbol traqueo-bronquial principal permeable. Pulmones adecuadamente insuflados, sin imágenes de condensación ni nódulos mayores a 2 mm. Esqueleto torácico sin lesiones significativas.

Impresión:
Examen sin hallazgos patológicos significativos.